TC de tórax
Hallazgos: Tubo traqueal bien posicionado. Árbol tráqueo bronquial principal permeable. No se observa la ocupación del bronquio derecho visto en estudio previo. Persisten de menor magnitud dos focos de condensación y vidrio esmerilado parchados peribronquiales en el lóbulo superior derecho y en menor medida en el lóbulo medio. Derrame pleural bilateral leve, asociado a atelectasia de los segmentos basales posteriores de los lóbulos inferiores. Mínimo derrame pericárdico. Corazón de tamaño normal. Grandes vasos mediastínicos de calibre y trayecto habituales. Vía venosa yugular derecha e izquierda, cambios de posición. Sonda enteral cursando por esófago torácico. Esqueleto torácico sin lesiones infiltrativas.
Impresión: Disminución de los focos de condensación y vidrio esmerilado del lóbulo superior derecho y el lóbulo medio. Derrame pleural bilateral leve, asociados a atelectasias pasivas basales. Leve derrame pericárdico. Resto del estudio sin cambios.